Tomografía computada de tórax
Hallazgos: Árbol tráqueo-bronquial principal permeable. Pulmones bien insuflados, sin imágenes de condensación ni nódulos mayores a 3 mm. Persiste imagen lineal parcialmente calcificada de 8 mm, asociada a líneas irregulares, en el segmento anterior del LSD, de aspecto cicatricial. No se observa derrame pleural. Corazón de tamaño normal. No se observa derrame pericárdico. Grandes vasos mediastínicos de trayecto y calibre normales. No se observan linfonodos mediastínicos ni hiliares aumentados de tamaño. Catéter de derivación ventrículo-peritoneal en pared torácica anterior derecha. Esqueleto torácico sin alteraciones significativas.
Impresión: Cambios de aspecto cicatricial del LSD, sin cambios respecto a examen previo.